TC de tórax
Hallazgos: Examen técnicamente limitado por artefacto de movimiento, sobretodo en las bases. Árbol tráqueo-bronquial principal permeable. Grandes vasos mediastínicos de trayecto y calibre normal. Pulmones bien insuflados, sin sombras de condensación. Nódulos de 8 y 3 mm en el segmento lingular inferior. Nódulo subpleural de 4 mm en el segmento posterior del lóbulo superior derecho. Quistes de contenido aéreo, de 8 mm en los segmentos apical y apicoposterior de ambos lóbulos superiores. No se observa derrame pleural. No se observa linfonodos mediastínicos aumentados de tamaño. Corazón de tamaño normal.
Impresión diagnóstica: Nódulos pulmonares bilaterales de aspecto inespecifico. Quistes pulmonares aislados bilaterales .